Hallazgos: Tráquea y bronquios principales permeables. No se aprecian imágenes de condensación. Persiste atelectasia parcial de los lóbulos inferiores de predominio izquierdo y del lóbulo medio. También engrosamiento septal liso basal bilateral. No se identifica nódulos pulmonares mayores de 5 mm. Derrame pleural izquierdo moderado de similar cuantía. Mínimo derrame pleural derecho. Corazón de tamaño conservado. Pericardio sin alteraciones. Grandes vasos mediastínicos de calibre conservado. Ateromatosis aórtica y de vasos supraaórticos sin cambios significativos. Arteria subclavia derecha aberrante. Linfonodos mediastínicos prevasculares, paratraqueales, subaórticos, subcarinales y paracardíacos e hiliares bilaterales sin cambios significativos. Esqueleto torácico sin lesiones traumáticas ni destructivas.
Impresión: Moderado derrame pleural izquierdo.. Atelectasia parcial de lóbulos inferiores y medio, sin cambios.